Tomografía computada de tórax
Descripción de hallazgos: Endoprótesis esofágica en todos sus segmentos. No se observa filtración de contraste oral esofágico, tampoco colecciones mediastínicas ni neumomediastino. Secuelas de esofagostomía cervical lateral izquierda.. Clips quirúrgicos anterolaterales izquierdos en tercio distal del esófago. Tráquea y bronquios principales permeables, con persistencia de engrosamiento parietal, mayor en lóbulo inferior izquierdo y ocupación bronquial del segmento basal posterior del lóbulo inferior izquierdo. No se identifican focos de condensación ni nódulos sospechosos. Moderado enfisema centrolobulillar. Escasas opacidades en vidrio esmerilado periféricas bilaterales. Leve derrame pleural bilateral. Pericardio fino, sin alteraciones. Corazón de tamaño normal. Calcificaciones en los velos de la válvula aórtica. Grandes vasos mediastínicos permeables y de calibre normal. Ateromatosis parcialmente calcificada coronaria, aórtica y de los vasos supraaórticos. Adenopatía subcarinal de 11 mm. Pequeños nódulos tiroideos bilaterales. No se observa lesiones óseas de carácter agresivo. Calcificaciones en las partes blandas perihumerales derechas.
Impresión diagnóstica: Endoprótesis esofágica in situ, sin hallazgos imaginológicos de filtración. Enfisema pulmonar moderado. Leve derrame pleural bilateral. Adenopatía subcarinal. Ateromatosis aórtica, coronaria y de vasos supraaórticos. Pequeños nódulos tiroideos.